TOMOGRAFÍA COMPUTADA DE TÓRAX
HALLAZGOS: Examen técnicamente adecuado, con buena opacificación de la arteria pulmonar y sus ramas. Defecto de llenado en la rama para el segmento anteromedial del lóbulo inferior izquierdo, adherido a la pared, no obstructivo, en similar localización respecto al estudio del diciembre de 2007. No se identifican otros defectos de llenado en el árbol pulmonar arterial. El tronco de la arteria pulmonar mide 28 mm. El corazón es de tamaño normal con una relación VD/VI menor a 1. Grandes vasos mediastínicos de tabique calibre conservados. Ateromatosis calcificada aórtica. Pulmones adecuadamente insuflados, sin imágenes de condensación ni nódulos de aspecto sospechoso. Cambios cicatriciales en ambos ápices pulmonares. Granulomas calcificados en lóbulo superior izquierdo sin cambios. No se observa derrame pleural ni pericárdico. No se visualizan linfonodos hiliares ni mediastínicos mayores de 10 mm. No se identifican lesiones óseas traumáticas ni destructivas en el esqueleto torácico. Cambios degenerativos de la columna dorsal.
IMPRESIÓN DIAGNÓSTICA: Tromboembolismo pulmonar en rama para segmento anteromedial del lóbulo inferior izquierdo, de aspecto crónico. Ateromatosis calcificada aórtica.